TOMOGRAFÍA COMPUTADA DE TÓRAX
HALLAZGOS: Tráquea y bronquios principales permeables, de calibre normal. Extensos focos en vidrio esmerilado con áreas de condensación de predominio periférico en todos los lóbulos pulmonares, con mayor compromiso del lóbulo superior derecho, que afectan en alrededor de un 50% del volumen pulmonar. Bandas parenquimatosas atelectásicas en lóbulos inferiores. Linfonodos mediastínicos y cervical inferior derecho levemente aumentados de tamaño. Corazón de tamaño normal. Sin derrame pericárdico. Grandes vasos mediastínicos de trayecto y calibre normal. Placas parietales calcificadas en aorta y vasos coronarios. Esqueleto torácico sin lesiones infiltrativas ni traumáticas evidentes.
IMPRESIÓN: Hallazgos descritos compatibles con neumonía por covid-19.